TOMOGRAFÍA COMPUTADA DE TÓRAX
HALLAZGOS: Árbol traqueo bronquial principal permeable. Opacidades pulmonares bi basales, de aspecto hipo ventilatorio. No observo focos de condensación. Aorta y arteria pulmonar de calibre normal. Calcificaciones en las arterias coronarias. Corazón de tamaño conservado, no hay derrame pericárdico ni derrame pleural. En los cortes inferiores de abdomen se observa ascitis peri hepática y peri esplénica.
IMPRESIÓN: Fenómenos de aspecto atelectásico en las bases pulmonares, no se demostró foco de condensación. Ascitis.